TC de tórax
Descripción de hallazgos: Árbol traqueo-bronquial principal permeable. Persiste engrosamiento septal de predominio bibasal. Ya no se identifican las áreas de vidrio esmerilado descritas en examen previo, persistiendo sólo tenue aumento de densidad parcheado en ambos lóbulos superiores. Retículo subpleural con bronquiolectasias por tracción sin cambios. Estabilidad en tamaño y número de los nódulos sólidos previamente descritos. No han aparecido nuevos nódulos. Superficies pleurales y pericardio sin alteraciones. Corazón y grandes vasos mediastínicos sin variaciones. Resto sin cambios significativos.
Impresión diagnóstica: Disminución significativa del vidrio esmerilado bilateral. Enfermedad pulmonar difusa con elementos de fibrosis, sin cambios.